Informe de TC de tórax
Antecedentes: Obs tromboembolismo pulmonar.
Descripción de hallazgos: Examen limitado por artefacto de movimiento respiratorio. Adecuado contraste de la arteria pulmonar y sus ramas. No se observa defectos de llene sugerentes de trombos. Tronco arterial pulmonar de calibre normal, mide 27 mm. Corazón aumentado de tamaño, por dilatación de las cámaras cardíacas derechas, con abombamiento hacia la izquierda del septo interauricular. Calcificaciones coronarias. Leve derrame pericárdico. Aorta torácica de calibre conservado, con algunas calcificaciones parietales. No se observa adenopatías. Leve derrame pleural bilateral, mayor a derecha. Tiroides heterogénea, con un nódulo hipodenso derecha y una pequeña burbuja de gas en el lóbulo derecho. Vía aérea principal permeable. Enfermedad pulmonar difusa caracterizada por bronquiectasias y bronquiolectasias por tracción, vidrio esmerilado y panalización subpleural, de predominio en lóbulos inferiores. En los lóbulos superiores y lóbulo medio se observa algunos focos de condensación y en vidrio esmerilado parcheados de predominio peribroncovascular. Leve enfisema pulmonar paraseptal. Esqueleto torácico sin lesiones infiltrativas.
Impresión: Sin evidencia tromboembolismo pulmonar. Cardiomegalia, con signos de sobrecarga de cámaras derechas. Derrame pleural bilateral mayor a derecha. Leve derrame pericárdico. Enfermedad pulmonar difusa fibrosante, con algunos focos de condensación y vidrio esmerilado en los lóbulos superiores, que pueden traducir infección sobreagregada o exacerbación. Nódulo tiroideo derecho. Ateromatosis aortocoronaria.